TC de tórax
Hallazgos: Se ha retirado el tubo traqueal. Árbol traqueo bronquial principal permeable. Leve dilatación bronquial en el lóbulo medio, asociado a algunas opacidades lineales, de aspecto cicatricial. Se ha resuelto el foco de condensación- atelectasia del LII. Nódulo de 5 mm en el lóbulo medio (imagen 181, sin cambios). Moderado enfisema centro acinar y paraseptal bilateral de predominio apical. No se observa derrame pleural. Finas bandas atelectásicas subsegmentarias basales bilaterales. Corazón de tamaño normal. No se observa derrame pericárdico. Grandes vasos mediastínicos de calibre y trayecto conservado. Placas calcificadas aórticas y de arterias coronarias. Linfonodos mediastínicos de tamaño normal. Tiroides de estructura heterogénea, con un nódulo hipodenso izquierdo de 7 mm, sin cambios. Esqueleto torácico sin lesiones óseas infiltrativas evidentes.
Impresión: Resolución del foco de condensación-atelectasia del LII y del derrame pleural bilateral. Resto del estudio sin cambios.